Hallazgos: Arbol traqueobronquial principal permeable. Vasos mediastínicos de trayecto y calibre conservado. Enfisema centrolobulillar de predominio en ambos vértices pulmonares, y enfisema paraseptal de distribución periférica, asociada a área en vidrio esmerilado y bronquiectasias por tracción. Esto último es más destacado en las regiones inferiores y se asocia a algunas zonas quísticas periféricas pequeñas de pared engrosada. No se observa derrame pleural. Nódulo calcificado de 2 mm en segmento basal lateral izquierdo. No se observan nódulos mediastínicos aumentados de tamaño. Corazón de tamaño normal. Algunas placas de ateroma calcificadas parietales.
Impresión: Enfisema pulmonar. Enfermedad pulmonar intersticial difusa relacionada al hábito tabáquico con aspecto de una neumonia intersticial descamativa.